Tomografía computada de tórax
Hallazgos: Examen técnicamente adecuado, con buena opacificación de la arteria pulmonar y sus ramas. No se observan defectos de llene en el árbol arterial pulmonar compatibles con trombos. Tronco de la arteria pulmonar de 19 mm de diámetro. Cámaras cardiacas de tamaño conservado, con relación VD/VI < 1. Grandes vasos mediastínicos sin alteraciones. No se observan linfonodos mediastínicos aumentados de tamaño. Se aprecia aumento del numero de linfonodos prevasculares, inespecíficos. Superficies pleurales y pericardio sin alteraciones. Árbol traqueo-bronquial principal permeable. Pulmones adecuadamente insuflados. Se observa foco de condensación en el segmento posterior del LSD, asociado a otro foco de condensación-atelectasia del segmento medial del lóbulo medio. Derrame pleural laminar derecho, asociado a pequeñas atelectasias subsegmentarias bibasales. Esqueleto torácico sin lesiones.
Impresión: Examen sin evidencias de tromboembolismo pulmonar. Foco de condensación del segmento posterior del LSD, inespecífico. Considerar posible etiología infecciosa. Foco de condensación-atelectasia del segmento medial del lóbulo medio, inespecífico. Derrame pleural laminar a derecha.